TC de tórax

Descripción de hallazgos:
Examen con adecuada opacificación de la arteria pulmonar y sus ramas, sin identificarse defectos de llene compatibles con trombos. En particular, ya no es visible el pequeño trombo del lóbulo inferior izquierdo. Tronco de la arteria pulmonar de 22 mm. Aorta de calibre normal, permeable. Ateromatosis aórtica. Corazón de tamaño normal, con relación VD/VI menor a 1. No se observa derrame pleural ni pericárdico. Adenopatías mediastínicas e hiliares bilaterales de hasta 12 mm, de leve mayor tamaño. Vía aérea principal permeable. Pequeño traqueocele posterolateral derecho. Leve aumento de extensión de la ocupación bilateral del espacio aéreo, con evolución a extensos focos de condensación predominantemente en los lóbulos inferiores, peribroncovasculares y periféricos, que se acompañan de discreta dilatación bronquial y disminución de volumen en los lóbulos inferiores. La extensión del compromiso impresiona menor del 70% del parénquima pulmonar. Leve acuñamiento del cuerpo vertebral T11. Leve dilatación de la vía biliar extrahepática de hasta 8 mm, de similar magnitud.

Impresión diagnóstica:
Sin evidencias de tromboembolismo pulmonar. Extensa neumonía multifocal, con leve progresión y evolución del vidrio esmerilado a condensaciones, con algunos signos de organización. Leve aumento de tamaño de las adenopatías mediastínicas. Acuñamiento de T11. Resto del estudio sin cambios.